Informe de TC de tórax

Hallazgos:
Árbol tráqueo bronquial principal permeable. Bandas lineales de aspecto cicatricial en ambos lóbulos superiores e inferiores, con bandas lineales densas y tracciones focales de los bronquios segmentarios. No se observan focos de condensación ni nódulos mayores a 4 mm. Escaso enfisema paraseptal apical derecho. Bandas atelectásicas bibasales. Nódulos calcificados en el segmento lingular superior de 3 mm, (imagen 139), sin relevancia patológica. Corazón de tamaño normal. Grandes vasos mediastínicos de trayecto y calibre conservado. Elongación de vasos supra aórticos. Placas de ateroma en nacimiento de carótida derecha, coronarias y aorta, siendo de aspecto complejo a nivel del cayado aórtico. No se observan linfonodos mediastínicos mayores a 10 mm. Nódulos tiroideos hipodensos bilaterales, los cuales pueden ser caracterizados de mejor manera con ultrasonido. Extensas lesiones osteoblásticas a nivel del esqueleto óseo apendicular y axial, comprometiendo también arcos costales y esternón.

Impresión:
Múltiples lesiones blásticas en esqueleto óseo axial, apendicular y pared costal, compatible con implantes secundarios Bandas lineales de aspecto cicatricial en ambos lóbulos superiores e inferior derecho. Ateromatosis aórtica, supra aórtica y coronaria, con placas complejas a nivel del cayado aórtico.